Informe de TC de tórax

Hallazgos:
Alambres de esternotomía línea media, impresionan discontinuos. Árbol traqueobronquial principal permeable. Foco de aumento aumento de atenuación en vidrio esmerilado en el segmento anterior del lóbulo superior derecho. Derrame pleural bilateral de moderada cuantía, asociado atelectasias pasivas en las porciones declive. Corazón de tamaño normal. Pericardio sin alteraciones. Grandes vasos mediastínicos de trayecto y calibre normales. Ateromatosis aortocoronaria. No se observa linfonodos mediastínicos aumentados de tamaño. Calcificaciones tiroideas derechas. Fractura compresiva del cuerpo vertebral de L1.

Impresión:
Foco de vidrio esmerilado, inespecífico. Derrame pleural moderado bilateral, asociado a atelectasias pasivas. Ateromatosis aortocoronaria. Fractura compresiva de L1.